Tomografía computada de tórax

Hallazgos:
Árbol traqueo-bronquial principal permeable. Tubo traqueal a 28 mm de la carina. No se observa imágenes de condensación ni nódulos. Atelectasias subsegmentarias en lóbulo inferior izquierdo y lóbulo superior derecho. Superficies pleurales y pericardio sin alteraciones. Corazón de tamaño normal. Grandes vasos mediastínicos de trayecto y calibre normales. No se observa linfonodos mediastínicos aumentados de tamaño. Esqueleto torácico sin lesiones agresivas. Espondilosis dorsal. Pequeños nódulos tiroideos bilaterales.

Impresión diagnóstica:
Atelectasia bilaterales. Nódulos tiroideos.